Tomografía computada de tórax
Descripción de hallazgos: Árbol traqueo-bronquial principal permeable. No se identifican focos de condensación. Bandas atelectásicas bibasales y algunas en vidrio esmerilado de aspecto hipoventilatorio. Mínimo derrame pleural derecho, de menor cuantía respecto estudio previo. En el segmento apical del lóbulo superior derecho se observa en nódulo sólido ya conocido, que ha aumentado significativamente de tamaño, midiendo en este control 16 mm (76). Se ha agregado otro nódulo sólido también apical derecho de 6 mm. Superficies pleurales y pericardio sin alteraciones Corazón de tamaño normal. Calcificaciones en arterias coronarias y stents. Calcificación en el plano del anillo mitral. Grandes vasos mediastínicos permeables. Calcificaciones parietales en arco aórtico y aorta descendente, de trayecto tortuoso. No se observan adenopatías mediastínicas. Deformidad del tórax secundario a severa cifoescoliosis, con cambios degenerativos de la columna dorsolumbar. Disminución difusa de la densidad ósea del esqueleto torácico. Imagen esclerótica de 11 mm de bordes bien definidos en el cuerpo vertebral de C7 y otras pequeñas en arcos costales bilaterales, sin cambios respecto a estudio previo.
Impresión diagnóstica: Nódulos pulmonares apical derechos, uno conocido con aumento significativo del tamaño y otro nuevo, con aspecto de metástasis de primario conocido. Mínimo derrame pleural derecho. Ateromatosis aorto-coronaria. Lesiones escleróticas en esqueleto torácico, que no muestran cambios.